TOMOGRAFÍA COMPUTADA DE TÓRAX
HALLAZGOS: Examen técnicamente adecuado, con buena opacificación de la arteria pulmonar y sus ramas. No se observa defectos de llene en el árbol arterial pulmonar compatibles con trombos. Tronco de la arteria pulmonar de calibre conservado. Cámaras cardiacas de tamaño conservado, con relación VD/VI < 1. Pericardio sin alteraciones Restantes vasos mediastínicos sin alteraciones. Ateromatosis calcificada aortocoronaria. No se aprecia linfonodos mediastínicos aumentados de tamaño. Derrame pleural leve bilateral. Árbol traqueo-bronquial principal permeable. Atelectasia parcial de los lóbulos inferiores. Retículo intralobulillar en la periferia del lóbulo medio. No son evidentes estas mismas alteraciones descritas anteriormente en ambos segmentos basales asociados debido a atelectasias descritas. No se identifica nódulos sospechosos. Artrodesis con fijación posterior y tornillos transpediculares visibles en últimas vertebras cervicales. Cage intersomático C7-T1. Aumento de volumen y densidad de las partes blandas de la región cervical anterior, con leve enfisema, posiblemente en el contexto postquirúrgico. Pequeño defecto diafragmático posterior izquierdo con herniación de tejido adiposo sin cambios respecto a estudios previos y sin signos de complicación.
IMPRESIÓN: Examen sin evidencias de tromboembolismo pulmonar. Atelectasias bibasales. Leve derrame pleural bilateral Ateromatosis aortocoronaria.